TC DE TÓRAX

HALLAZGOS:
Examen limitado por movimiento de la paciente. Adecuada representación de la arteria pulmonar hasta sus ramas secundarias. No se observan defectos de llenado sugerentes de trombos. Calibre del tronco de la arteria pulmonar alcanza 2,9 cm. No se observa derrame pericárdico. Neumotórax a izquierda con desplazamiento de estructuras mediastínicas a contralateral. Condensación pulmonar atelectasica y leve derrame pleural ipsilateral. Pequeñas bulas apicales izquierdas de hasta 6 mm. El calibre de las arterias bronquiales se encuentra dentro de lo normal. No se observan adenopatías hiliares ni mediastínicas. Signos de by pass gástrico sin signos de complicación.

IMPRESIÓN:
Examen negativo para TEP. Neumotórax izquierdo con leve a moderado desplazamiento de estructuras mediastínicas Bulas apicales izquierdas Signos de bypass gástrico.